Hallazgos:
Tráquea permeable. Secreciones en bronquios del lóbulo inferior derecho. No hay cambios significativos en extensión ni densidad de las condensaciones y nódulos centrolobulillares bilaterales, persistiendo las cavitaciones en el lóbulo superior derecho. Se han instalado dos catéteres multipropósito de drenaje pleural, uno en cada receso costofrénico posterior. Moderado derrame pleural derecho y leve izquierdo, ambos de menor cuantía respecto estudio previo y con leve mayor expansión parcial de lóbulos inferiores. Corazón y grandes vasos sin cambios. Mínimo derrame pericárdico. Múltiples adenopatías mediastínicas sin variaciones significativas. El resto del estudio no presenta cambios significativos. Vías venosas centrales derechas, con extremo distal en vena cava superior.